Informe de TC de tórax
Descripción de hallazgos: Examen técnicamente adecuado, con buena opacificación de la arteria pulmonar y sus ramas. No se observan defectos de llene en el árbol arterial pulmonar compatibles con trombos. Signos de hipertensión pulmonar caracterizados por aumento del diámetro de tronco y arterias pulmonares derecha e izquierda. El tronco de la arteria pulmonar mide hasta 32 mm de diámetro. Cámaras cardiacas de tamaño conservado, con relación VD/VI < 1. Grandes vasos mediastínicos sin alteraciones. Ateromatosis cálcica aórtica. No se observan linfonodos mediastínicos aumentados de tamaño. No se observa derrame pleural ni pericárdico. Árbol traqueo-bronquial principal permeable, con engrosamiento difuso de las paredes de bronquios fuente, lobares, segmentarios y subsegmentarios. Focos parcheados de vidrio esmerilado de predominio en lóbulos inferiores sugerentes de focos de bronquiolitis. Pueden estar en contexto inflamatorio infeccioso. No se observan focos de condensación. Bandas atelectásicas bibasales.
Impresión: Examen sin evidencias de tromboembolismo pulmonar. Signos de hipertensión pulmonar. Imágenes focales parenquimatosas parcheadas que pueden estar en contexto inflamatorio - infeccioso. Signos de bronquitis crónica. Ateromatosis cálcica aórtica.